TC de tórax

Hallazgos:
Se obtuvo buena representación del tronco y las ramas de la arteria pulmonar. No se observan defectos de llenado sugerentes de trombos. Calibre del tronco de la arteria pulmonar alcanza 2,3 cm. La relación entre el diámetro del ventrículo derecho y el ventrículo izquierdo es menor a 1. No se observa derrame pericárdico ni derrame pleural. A nivel del parénquima pulmonar no observo focos de condensación, algunos fenómenos hipoventilatorios bilaterales. El calibre de las arterias bronquiales se encuentra dentro de lo normal.

Impresión diagnóstica:
Examen negativo para TEP.